Informe de TC de tórax
Hallazgos: Árbol traqueo bronquial principal permeable. Pulmones adecuadamente insuflados. No se observa focos de condensación ni nódulos mayores de 4 mm. Leve enfisema paraseptal en ambos lóbulos superiores. No se observa derrame pleural ni neumotórax. Grandes vasos mediastínicos de trayecto y calibre conservado. Catéter venoso central con su extremo distal en vena braquiocefálica izquierda. Calcificaciones parietales en arco aórtico y arterias coronarias. Corazón de tamaño normal. Persiste leve cantidad de líquido pericárdico. No se observan linfonodos mediastínicos aumentados de tamaño. Nódulo tiroideo izquierdo, sin cambios. Esqueleto torácico sin lesiones.
Impresión diagnóstica: Examen sin cambios significativos respecto a examen previo.